Informe de TC de tórax

Hallazgos:
Vía aérea principal permeable. No se observa foco de condensación ni nódulos mayores de 4 mm. Superficies pleurales lisas. No se observa derrame pleural. Corazón de tamaño normal. Calcificación de arterias coronarias. Grandes vasos del mediastino de calibre normal. Ateromatosis aórtica cálcica. No se observa lesión traumática ni destructiva del esqueleto torácico.

Impresión:
Examen sin evidencias de diseminación torácica. Ateromatosis aortocoronaria.